Informe de TC de tórax
Descripción de hallazgos: Árbol tráqueo-bronquial principal permeable. Algunas pequeñas imágenes endoluminales traqueales y en el bronquio fuente derecho con aspecto de secreciones. Pulmones adecuadamente insuflados. No se observa focos de condensación pulmonar. Pequeñas imágenes nodulares calcificadas menores de 3mm. Dos nódulos ovalados, de 7mm, de contornos bien definidos, sin evidencias de calcificaciones, en la língula y en el segmento basal posterior derecho. No hay evidencia de derrame pleural ni neumotórax. Aorta elongada con algunas placas ateromatosas cálcicas parietales. Calcificaciones en las coronarias. Arteria subclavia derecha aberrante como variante anatómica. El diámetro de su origen es de 2.5 cm. Linfonodos mediastínicos de tamaño dentro de límites normales. Corazón de tamaño normal. Nódulo hipodenso en lóbulo tiroideo derecho de 6mm.
Impresión: Nódulos pulmonares de carácter indeterminado. Se sugiere controlar en 3 meses. Nódulo tiroideo a derecha. Ateromatosis cálcica aórtica y coronaria.